TC de tórax

Hallazgos:
Árbol tráqueo-bronquial principal permeable. Atelectasias subsegmentarias en el lóbulo medio. Sin imágenes de nódulos pulmonares ni signos de enfermedad intersticial. No se observa patrón de atenuación en mosaico. No se observa derrame pleural. Signos de tromboembolismo pulmonar crónico bilateral, con trombos de aspecto lineal que siguen el trayecto de la arteria interlobar y los segmentos basales en ambos lados. Estos trombos no presentan variaciones al comparar con estudio de noviembre del 2010. No se han agregado signos de tromboembolía aguda. Grandes vasos mediastínicos de trayecto y calibre normal. La arteria pulmonar mide 23mm a nivel de su bifurcación. No se observa dilatación de arterias bronquiales. Corazón de tamaño normal, con relación VD/VI menor a 1. Adyacente a la pared lateral del ventrículo derecho, contactando con el pericardio se observa una imagen ovalada, con densidad líquida, que mide 41mm y no presenta cambios al comparar con estudio anterior. No se observa linfonodos mediastínicos aumentados de tamaño.

Impresión:
Signos tomográficos compatibles con tromboembolismo pulmonar crónico, sin cambios significativos al comparar con estudio previo del 2010. Formación quística en el ángulo cardiofrénico derecho con aspecto de un quiste pericárdico, también sin variaciones.